TC de tórax
Hallazgos: Tráquea y bronquios principales permeables y de calibre normal. En el parénquima pulmonar no se observan nódulos ni signos de compromiso intersticial. Superficies pleurales normales. Grandes vasos de configuración y calibre conservado. Corazón de tamaño normal. No se observan linfonodos hiliares o mediastínicos aumentados de tamaño.
Impresión: Examen sin hallazgos sugerentes de diseminación secundaria intratorácica.